TOMOGRAFÍA COMPUTADA DE TÓRAX

HALLAZGOS:
Examen técnicamente adecuado, con buena opacificación de la arteria pulmonar y sus ramas. No se observan defectos de llene en el árbol arterial pulmonar compatibles con trombos. El tronco de la arteria pulmonar mide aproximadamente 32 mm. Cámaras cardiacas de tamaño conservado, con relación VD/VI < 1. Grandes vasos mediastínicos permeables. Ateromatosis aórtica y de vasos supraaórticos. No se observa linfonodos mediastínicos mayores de 10 mm. Superficies pleurales y pericardio sin alteraciones. Vía aérea principal permeable. No se identifica imágenes de condensación ni nódulos sospechosos. Esqueleto torácico sin lesiones traumáticas ni destructivas. Hígado con quiste de aspecto simple en el lóbulo derecho de 7 mm.

IMPRESIÓN:
Examen sin evidencia de tromboembolismo pulmonar. Leve dilatación del tronco de la arteria pulmonar. Ateromatosis aórtica y de vasos supraaórticos.